TC DE TÓRAX
HALLAZGOS: Árbol traqueo-bronquial principal permeable. No se observa imágenes de condensación. Múltiples nódulos sólidos bilaterales, de bordes bien definidos, de distribución difusa y azar, de hasta 18 mm Superficies pleurales y pericardio sin alteraciones. Leve derrame pleural izquierdo. Corazón de tamaño normal. Aorta y arteria pulmonar de calibre normal. Adenopatías mediastínicas prevasculares, subaorticas, paratraqueales superiores e inferiores y subcarinales de hasta 34 mm. Adenopatías hiliares bilaterales formando conglomerados de hasta 38 mm. Adenopatías retrocrurales, la mayor a derecha de 14 mm. Esqueleto torácico sin lesiones traumáticas ni infiltrativas evidentes. Vesícula biliar poco distendida, de pared no evaluable, con contenido denso. Bazo de tamaño en límite alto, mide 12 cm en su eje mayor. Adenopatías retroperitoneales de hasta 34 mm.
IMPRESIÓN: Múltiples nódulos pulmonares bilaterales, compatible con implantes secundarios de primario no evidente. Adenopatías mediastínicas, hiliares y retrocrurales. Leve derrame pleural izquierdo. Contenido denso vesicular. Se sugiere estudiar dirigidamente. Esplenomegalia leve. Adenopatías retroperitoneales.